Tomografía computada de tórax
Hallazgos: Examen limitado por artefacto de movimiento respiratorio. Adecuada opacificación de la arteria pulmonar y sus ramas. No se observan defectos de llenado en la circulación arterial pulmonar compatibles con trombos. Tronco de la arteria pulmonar de 24 mm de diámetro. Cámaras cardiacas con leve aumento de tamaño de las cavidades derechas. Calcificaciones coronarias. Aorta y vena cava superior de calibre normal. Árbol traqueo-bronquial principal permeable. Secreciones en el bronquio fuente derecho. Ha aparecido un foco de condensación peribroncovascular central que compromete todos los segmentos del lóbulo inferior derecho, especialmente el basal posterior. Otras imágenes de condensación pequeñas centrales en los segmentos posterior del lóbulo superior derecho, lóbulo medio y segmentos basales posterior y anteromedial del lóbulo inferior izquierdo. No se observa nódulos sospechosos. Superficies pleurales y pericardio sin alteraciones. No se observan linfonodos mediastínicos aumentados de tamaño. Esqueleto torácico sin lesiones de aspecto agresivo. Se ha instalado catéter venoso central yugular derecho con extremo distal en vena cava superior.
Impresión diagnóstica: Examen sin evidencias de tromboembolismo pulmonar. Focos de condensación bilaterales, con mayor compromiso del lóbulo inferior derecho, compatibles con proceso inflamatorio-infeccioso. Ateromatosis coronaria.